INFORME DE TC DE TÓRAX

HALLAZGOS:
Árbol traqueo-bronquial principal permeable. Pulmones adecuadamente insuflados. Focos de condensación y opacidades en vidrio esmerilado parcheados asociadas a engrosamiento septal determinando patrón en empedrado. Estas imágenes de ocupación del espacio aéreo presentan distribución periférica y en menor medida peribroncovascular, predominando en segmentos posteriores. Superficies pleurales y pericardio sin alteraciones. Corazón de tamaño normal. Calcificación de arterias coronarias. Grandes vasos mediastínicos de trayecto y calibre normales. Escasas calcificaciones parietales en el arco aórtico. No se observan linfonodos mediastínicos mayores de 10mm. Esqueleto torácico sin lesiones infiltrativas ni traumáticas. Disminución difusa de la densidad hepática compatible con esteatosis. Lesión redondeada hipodensa de aspecto quístico de 14 mm en segmentos VII-VII.

IMPRESIÓN:
Hallazgos tomográficos altamente sugerentes de neumonía COVID-19. Ateromatosis aortocoronaria. Esteatosis hepática. Lesión hepática de aspecto quístico.